TC de tórax

Descripción de hallazgos:
Persisten los múltiples nódulos pulmonares compatibles con metástasis. Se compara los nódulos de los siguientes segmentos (medida anterior en paréntesis). - apico posterior LSI: 13 mm (9 mm). - língula: 22 mm (16 mm) - posterior del LII: 21 mm (15 mm). - posterior del LID: 15 mm (13 mm). - superior del LID: 23 mm (22 mm). Algunos nódulos tienen centro hipodenso de aspecto necrótico. No se observan focos de condensación. Superficies pleurales normales. Grandes vasos y corazón sin variaciones. No se observan linfonodos mediastínicos aumentados de tamaño.

Impresión:
Aumento de tamaño de nódulos pulmonares en control.